Tomografía computada de tórax
Descripción de hallazgos: Árbol traqueobronquial principal permeable. Pulmones poco insuflados, con opacidades hipo ventilatorias basales bilaterales. Bulas aisladas en la base derecha. Nódulo de 4 mm en lóbulo superior izquierdo (imagen 99) con características de linfonodo. No se demostró adenopatías hiliares o mediastínicas. Corazón de tamaño normal. Aorta torácica y arteria pulmonar de calibre conservado, no observo adenopatías hiliares ni mediastínicas. No hay derrames pleural, ni pericárdico. En la estructura ósea torácica no observo lesiones destructivas.
Impresión: Sin evidencia de diseminación torácica.